TC de tórax

Hallazgos:
Árbol tráqueo-bronquial principal permeable. Pulmones bien insuflados, sin imágenes de condensación. No se observa derrame pleural ni neumotórax. Grandes vasos mediastínicos de trayecto y calibre normales. Linfonodos mediastínicos de tamaño normal. Corazón de tamaño normal.

Impresión:
Examen sin evidencias de diseminación intratorácica de su enfermedad de base.